TC de tórax

Hallazgos:
Examen técnicamente adecuado, con buena opacificación de la arteria pulmonar y sus ramas. Defecto de llene de la rama subsegmentaria apicoposterior del lóbulo superior izquierdo, compatible con un pequeño trombo. Tronco de la arteria pulmonar de 26 mm de diámetro. Cámaras cardiacas de tamaño conservado, con relación VD/VI < 1. Calcificaciones de las válvulas mitral y aórtica. Grandes vasos mediastínicos sin alteraciones. Aorta con calcificaciones parietales. Linfonodos aumentados de tamaño supraclaviculares izquierdos, mediastínicos prevasculares, paratraqueales superiores derechas, inferiores bilaterales, subcarinales, subaórticos, paraaorticos, retrocrurales e hiliares bilaterales hasta 22 mm en la región paratraqueal inferior izquierda, sin cambios respecto a examen previo. Persiste engrosamiento intersticial peribroncovascular e interlobulillar y los nódulos pulmonares bilaterales, poco definidos, de 1 a y 8 mm. Derrame pleural bilateral, mayor a derecha y de mayor cuantía que en examen previo. Ha aparecido una condensación parcial del segmento lateral del lóbulo medio. Árbol traqueo-bronquial principal permeable. Disminución de altura de cuerpos vertebrales dorsales medios.

Impresión:
Tromboembolismo pulmonar izquierdo sin signos de sobrecarga ventricular derecha. Condensación parcial del lóbulo medio. Compromiso intersticial pulmonar bilateral, sin cambios. Nódulos pulmonares bilaterales de naturaleza indeterminada, sin cambios. Adenopatías mediastínicas, hiliares y supraclaviculares, sin cambios. Ateromatosis calcificada aortocoronaria.